Hallazgos:
Cambios post quirúrgicos de esofagectomia parcial con ascenso gástrico por la región posterior del mediastino. Remanente de esófago cervical dilatado. Tráquea y bronquios permeables y de calibre normal. Nódulo en vidrio esmerilado de 4 mm en el segmento superior del lóbulo inferior izquierdo. Leve derrame pleural derecho sin signos de loculación. Finas bandas atelectásicas basales derechas. Aorta de trayecto normal, mide 39 mm de diámetro en aorta ascendente. Cayado aortico y aorta descedente de calibre normal. Corazón de tamaño normal. Pericardio sin alteraciones, no se identifica derrame pericárdico. Linfonodos mediastínicos de hasta 8 mm en eje corto. Parènquima tiroideo hetrogéneo. Reservorio de quimioterapia en región pectoral derecha, con extremo distal del catéter en vena cava superior.

Impresión:
Leve derrame pleural derecho. Nódulo pulmonar basal izquierdo de aspecto indeterminado. Dilatación de la aorta ascendente.